DESCRIPCIÓN DE HALLAZGOS: El examen confirma un gran crecimiento del lóbulo tiroídeo derecho con componente algo torácico, debido a la presencia de múltiples nódulos con realce heterogéneo y calcificaciones, que se insinúa en el mediastino de la región supraaórtica. En el mediastino anterior hay una masa bien delimitada, que no contacta al tiroides, está ubicada por delante y a la izquierda de la aorta ascendente y la arteria pulmonar, mide 9 x 7 cm, presenta una densidad espontánea heterogénea pero con áreas calcificadas y otras de tejido blando hiperdenso y una intensa captación de contraste, similar a la del tiroides, cabe consignar que la irrigación de dicha masa impresiona que depende de vasos tiroídeos inferiores. El corazón y los vasos del mediastino son de calibre y trayecto normal, con algunas calcificaciones en el arco aórtico. No hay derrame pleural ni pericárdico. Tráquea y vía aérea central permeables de calibre normal. Pulmones disminuidos de volumen, elevación del hemidiafragma izquierdo y fenómenos atelectásicos en la base pulmonar izquierda. No se demostró lesiones óseas sospechosas.
IMPRESIÓN: Gran masa mediastínica, que impresiona corresponder a un nódulo de tejido tiroídeo ectópico por su comportamiento con el contraste. Elevación del hemidiafragma izquierdo, probablemente por parálisis. Bocio nodular con componente intratorácico. Ateromatosis aórtica.